HALLAZGOS:
Adecuado contraste de arteria pulmonar y ramas arteriales pulmonares izquierdas. No se observa defectos de llene sugerentes de trombos. El tronco de la arteria pulmonar mide 30 mm. Aorta permeable con arco a derecha. Corazón de tamaño conservado. Moderado derrame pericárdico. Linfonodos mediastínicos de tamaño normal. Traquea y bronquios principales izquierdos permeables. Neumonectomía derecha. No se observa imágenes de condensación en el pulmón izquierdo. El espacio post neumonectomía derecho se encuentra ocupado por líquido y gas, con un tubo con extremo en su segmento medio. Tiroides aumentada de tamaño, con una imagen nodular hipodensa de 12 mm en el lóbulo izquierdo.

IMPRESIÓN:
Examen sin evidencias de tromboembolismo pulmonar. Derrame pericárdico. Neumonectomía derecha. Arco aórtico derecho. Bocio nodular.